Informe de TC de tórax

Antecedentes:
Obs TEP. Sospecha neumonia x covid 19. DD 1450

Hallazgos:
Adecuada opacificación de la arteria pulmonar y sus ramas principales, no identificando defectos de llene en el árbol arterial sugerente de tromboembolismo pulmonar. Cambios postquirúrgicos de revascularización miocárdica. Adecuada relación de las cámaras cardíacas, sin signos de sobrecarga ventricular derecha. Calcificaciones coronarias y en el plano valvular aórtico. Tronco de la arteria pulmonar de calibre normal, mide 28 mm. Aorta torácica de calibre conservado, con moderada calcificación parietal en el arco y aorta descendente. Troncos supraaórticos de calibre conservado, permeables, con moderada calcificación. Pericardio fino, sin derrame. No se identifica derrame pleural. Vía aérea central principal permeable. Extensas opacidades en vidrio esmerilado bilateral en todos los lóbulos pulmonares, con compromiso peribronquial y periférico algo mayor hacia los lóbulos inferiores y en lóbulo superior derecho. Adenopatías prevascular de 11 mm, paraaórtica de 15 mm e hiliares bilaterales de hasta 14 mm. Engrosamiento difuso del esófago torácico en su tercio distal, con adenopatías paraesofágicas adyacentes de hasta 10 mm. Esqueleto torácico sin lesiones agresivas evidentes.

Impresión diagnóstica:
Estudio negativo para tromboembolismo pulmonar. Hallazgos pulmonares son sospechosos de extensa neumonía covid 19. Cambios postquirúrgicos de revascularización miocárdica. Ateromatosis aórtica y de vasos supraaórticos. Adenopatías mediastínicas e hiliares bilaterales. Engrosamiento parietal del esófago torácico distal con adenopatías adyacentes, se sugiere evaluar dirigidamente.